Informe de TC de tórax

Hallazgos:
Árbol tráqueo-bronquial principal permeables con escasa cantidad de secreciones. Grandes vasos mediastínicos de trayecto normales. La aorta ascendente mide 46 mm y la descendente 32 mm. El tronco de la arteria pulmonar mide 22 mm Pulmones bien insuflados, sin imágenes de condensación ni nódulos. Bandas atelectásicas o cicatriciales pequeñas bibasales. No se observa derrame pleural. Adenopatías retrocurales la mayor de ellas de 15 mm. Adenopatía posterior paraortica de 14 mm Corazón de tamaño normal. Sutura de esternotomía indemne. Clips quirúrgicos de revascularización miocárdica. Adenopatías cervicales inferiores izquierdas con un conglomerado de 32 mm de diámetro.

Impresión:
Adenopatías retrocrural y para-aortica. Adenopatías cervicales inferiores izquierdas. Dilatación de aorta ascendente.